TC de tórax

Descripción de hallazgos:
Arbol traqueobronquial principal permeable. Pulmones bien insuflados. No se observan imágenes de condensación ni derrame pleural. Corazón de tamaño normal. Tronco de la arteria pulmonar de calibre normal (2,4 cm). Adenopatía de 16 mm en ventana aortopulmonar. Se observa un catéter con extremo distal en vena cava superior. Nódulo tiroideo izquierdo de 8 mm.

Impresión:
Adenopatía mediastínica en ventana aortopulmonar. Nódulo tiroideo izquierdo que se sugiere estudiar con ecografía tiroidea. Resto del examen sin hallazgos de carácter patológico.